Descripción de hallazgos: Examen técnicamente adecuado, con buena opacificación de la arteria pulmonar y sus ramas. Dilatación y defectos de llene en rama pulmonar principal derecha con extensión del trombo a ramas arteriales de lóbulo superior, medio e inferior y a izquierda se visualizan defectos de llene compatibles con trombos en ramas arteriales de língula, y ramas arteriales segmentarias basal posterior y lateral. Tronco de la arteria pulmonar de 22 mm de diámetro. Cámaras cardiacas de tamaño conservado, con relación VD/VI < 1. Grandes vasos mediastínicos sin alteraciones. No se observan linfonodos mediastínicos aumentados de tamaño. Derrame pleural laminar izquierdo. Pericardio sin alteraciones. Árbol traqueo-bronquial principal permeable. Traqueocele de 9 mm. Pulmones sin imágenes de condensación ni nódulos. Esqueleto torácico sin lesiones.
Impresión: Tromboembolismo pulmonar de rama principal derecha y ramas segmentarias izquierdas de aspecto agudo, sin signos de sobrecarga ventricular. Derrame pleural laminar izquierdo.